Tomografía computada de tórax
Descripción de hallazgos: Tubo traqueal cercano a la carina. Defecto de la pared posterior de la traquea. Las opacidades pulmonares bilaterales han disminuido al comparar con estudio anterior. Se ha agregado un foco de condensación en la língula y se ha hecho presente una condensación en el lóbulo inferior izquierdo, lóbulo que se observaba atelectásico en el estudio anterior. Se ha resuelto la atelectasia en el lóbulo inferior derecho. Derrame pleural bilateral leve a moderado, mayor a derecha. Atelectasia pasiva adyacente al derrame. Grandes vasos mediastínicos y corazón sin cambios. Vías venosas con extremo en vena cava superior. Disminución de altura de cuerpos vertebrales dorsales medios.
Impresión diagnóstica: Disminución del compromiso alveolar bilateral al comparar con estudio anterior. Focos de condensación en la língula y lóbulo inferior izquierdo que pudieran estar en el contexto de un compromiso infeccioso reciente. Derrame pleural bilateral mayor a derecha. Defecto en la pared posterior de la región inferior de la traquea.